TC de tórax

Descripción de hallazgos:
Tráquea y bronquios principales permeables. Aorta y vasos supraaórticos de trayecto y calibre normales. Leve engrosamiento parietal concéntrico de la aorta torácica en toda su extensión y en el origen de los vasos supraaórticos. No se observan signos inflamatorios en el tejido adiposo mediastínico circundante. Escasas placas calcificadas a nivel del arco aórtico. No se observa linfonodos mediastínicos aumentados de tamaño. Cámaras cardíacas de tamaño normal. Pericardio fino. No se observa foco de condensación. No se observa derrame pleural. Las imágenes de bronquiolitis celular descritas en lóbulo superior y lóbulo medio examen previo han desaparecido. Persisten sólo algunas imagenes de impactación mucosa en bronquios subsegmentarios.

Impresión:
Discreto engrosamiento parietal concéntrico de la aorta torácica y vasos supraaórticos compatible con diagnóstico de referencia. Remisión de los signos de bronquiolitis celular descritos en el examen previo.